TC de tórax
Hallazgos: Se obtiene contraste adecuado de la arteria pulmonar. Tronco de la arteria pulmonar de calibre normal mide hasta 29 mm de diámetro transverso. No se observa imágenes de trombo. Las cámaras cardíacas se observan de mayor tamaño en relación a control previo. Relación VD/VI menor a 1. Árbol tráqueo-bronquial principal permeable. Aumento de grosor del intersticio axial y periférico (septos interlobulillares engrosados) asociado a micronodulos de distibución perilinfática. Condensaciones focales de lóbulo medio y segmento superior del LID, con áreas parcheadas de atenuación en vidrio esmerilado en el parénquima adyacente e imágenes centrolobulillares con morfología en arbol en brote. Leve derrame pleural derecho, de mayor disposición en cisura mayor. Numerosas adenopatías mediastínicas e hiliares derechas, que han aumentado de tamaño. Algunas presentan centro hipodenso sugerente de necrosis.
Impresión: Examen negativo para TEP. Múltiples focos de condensación, asociado a signos de impactación mucosa de la vía aérea fina, compatible con proceso inflamatorio-infeccioso. El compromiso del intersticio axial y periférico es compatible con linfangitis carcinomatosa.